TC DE TÓRAX

HALLAZGOS:
Vía aérea central permeable. Han aparecido múltiples pequeños focos de relleno alveolar asociados a opacidades en vidrio esmerilado de predominio en el lóbulo inferior izquierdo, y en menor medida en la língula, lóbulo inferior derecho y lóbulo medio. Finas bandas atelectásicas en lóbulo medio e inferior derecho, que determina disminución de volumen y ascenso del hemidiafragma ipsilateral. Leve derrame pleural derecho, con dos pequeño lóculos: el mayor se ubica en el segmento lateral del lóbulo medio y anterior del lóbulo inferior derecho y mide 72 cm de extensión y 11 mm de grosor, el segundo se encuentra en segmento basal posterior del lóbulo inferior derecho mide aproximadamente 30 mm de extensión y 8 mm de grosor. Corazón de tamaño normal. No se observa derrame pericárdico. Grandes vasos mediastínicos de trayecto calibre conservados. No se observan adenopatías mediastínicas ni hiliares. No se observan lesiones óseas traumáticas ni destructivas.

IMPRESIÓN DIAGNÓSTICA:
Focos de relleno alveolar y opacidades en vidrio esmerilado de predominio en lóbulo inferior izquierdo, asociado a bandas atelectásicas y leve derrame pleural parcialmente tabicado a derecha, hallazgos que pueden ser secundarios a daño pulmonar a quimioterapia o en contexto inflamatorio infeccioso.